Descripción de hallazgos:
Árbol traqueo-bronquial principal permeable. Tubo endotraqueal con su extremo a 50 mm de la carina. Pulmones bien insuflados, con leve derrame pleural bilateral asociado a condensaciones atelectásicas en ambos lóbulos inferiores, mayor a izquierda, similar a examen previo. Defectos de llene endovasculares en ramas lobar del LSD, y subsegmentarias de segmentos anteriores de ambos lóbulos superiores, compatibles con trombos en similar localizacion respecto a TC previa. Tronco de la arteria pulmonar de 25 mm de diámetro. Relación VD/VI < 1. Ambos valores en rango normal. Aorta torácica y troncos arteriales supraaórticos sin alteraciones. Catéter venoso central yugular derecho con su extremo en vena cava superior. Corazón de tamaño normal. Pericardio sin alteraciones. Esófago distal dilatado. Gran hernia hiatal con ascenso completo del estómago y rotación órgano-axial de éste. El estómago se observa francamente menos distendido que en examen previo. Existe además ascenso del cuerpo y cola del páncreas a través de la hernia hiatal. Sonda enteral avanzada hasta el abdomen. Linfonodos mediastínicos de tamaño normal. Esqueleto torácico sin lesiones.

Impresión:
Tromboembolismo pulmonar en ambos lóbulos superiores. Leve derrame pleural bilateral asociado a condensaciones atelectásicas en ambos lóbulos inferiores, similar a examen previo. Hernia hiatal gigante con estómago y parte del páncreas intratorácicos, con menor distensión gástrica que en examen previo.